Hallazgos: Tráquea y bronquios principales permeables. No se observan imágenes de condensación ni nódulos sospechosos. Superficies pleurales sin alteraciones. Corazón de tamaño normal. Pericardio fino. Grandes vasos mediastínicos de trayecto y calibre conservado. Dilatación sacular y calcificaciones parietales del arco de la vena ácigos con defectos de llenado parcial en su lumen y en la desembocadura en la vena cava superior, siendo esté último pequeño y parcial, periférico y de bordes obtusos. Placas de ateroma calcificadas en el arco aórtico. No se observa linfonodos mediastínicos aumentados de tamaño. Esqueleto torácico sin lesiones de aspecto agresivo.
Impresión: Sin evidencia de diseminación torácica. Signos de trombosis venosa crónica no oclusiva del cayado de la vena ácigos y su desembocadura en la vena cava superior. Ateromatosis aórtica leve.